Informe de TC de tórax
Hallazgos: Artefacto de movimiento respiratorio y adquisición en espiración, lo que limita la interpretación del examen. Árbol traqueo-bronquial principal permeable, con abundantes secreciones mucosas a nivel de la tráquea. Se ha retirado tubo endotraqueal. Catéter venoso central yugular derecho con extremo distal en vena cava superior. Ascenso de hemidiafragma derecho. No se observa focos de condensación ni de vidrio esmerilado. Reexpansión significativa de las atelectasias de los segmentos basales de los lóbulos inferiores. No se observan nódulos pulmonares de carácter sospechoso. Pequeños nódulos calcificados derechos, benignos. Derrame pleural bilateral laminar, de menor magnitud que en estudio previo. Dilatación del tronco de la arteria pulmonar, de 36 mm. Vena cava superior izquierda persistente drenando al seno coronario, como variante anatómica. No se observa vena innominada. Calcificaciones en la raíz aórtica. Corazón de tamaño aumentado a expensas de las aurículas. Ateromatosis coronaria. Pericardio sin alteraciones. Calcificaciones en el anillo mitral. No se observan linfonodos mediastínicos aumentados de tamaño. Sonda enteral con extremo distal en el antro del estómago. Esófago dilatado, con gas en el lumen. Muy pequeña hernia hiatal por deslizamiento. Signos de mastectomía izquierda. Sin lesiones óseas de carácter agresivo.
Impresión: Reexpansión parcial de atelectasias de lóbulos inferiores. Derrame pleural laminar bilateral, de menor magnitud que en estudio previo. Signos de hipertensión pulmonar. Dilatación de las aurículas. Ateromatosis aortocoronaria.